TC de tórax
Hallazgos: Árbol traqueo bronquial principal permeable. No se observa imágenes de condensación ni nódulos mayores de 4 mm. No han aparecido nuevos nódulos pulmonares. Nódulos calcificados benignos. Leve enfisema paraseptal y centrolobulillar, sin cambios significativos. Superficies pleurales y pericardio sin alteraciones. Corazón de tamaño normal. Grandes vasos mediastínicos de calibre y trayecto normales. No se observa linfonodos mediastínicos aumentados de tamaño. Persiste el linfonodo hiliar derecho de 10 mm, sin cambios. Aumento de densidad en elementos posteriores de la 9ª vértebra torácica, sin cambios significativos respecto a estudios disponibles del 2016
Impresión: Examen sin evidencia de diseminación torácica. Leve enfisema pulmonar.